Informe de TC de tórax
Hallazgos: Sonda marcapasos por yugular derecho con electrodo dirigido hacia tracto de salida del VD. Corazón y grandes vasos mediastínicos de calibre y trayecto normal, no se evidencian adenopatías mediastínicas. Superficies pleurales, pericardio sin alteraciones. Pulmones poco insuflados, opacidad hipo ventilatoria basal posterior bilateral. Nódulos de 5 mm en lóbulo medio (imagen 78), y en lóbulo inferior izquierdo (imagen 108) sin cambios. No observo foco de condensación pulmonar. Tráquea y grandes bronquios permeables.
Impresión: Pequeños nódulos pulmonares, de comportamiento benigno (estables por más de 2 años).